HALLAZGOS: Tráquea y bronquios principales permeables. Múltiples adenopatías axilares bilaterales. Un número importante de ellas han aumentado de tamaño. En el mediastino se observa varios linfonodos prevasculares esféricos, algunos de los cuales han aumentado de tamaño (dos preaorticos de 0,7 a 1 cm y otro de 0,4 a 0,8 cm). Las adenopatias intercostales inferiores izquierdas han aumentado de tamaño (la mayor de ellas aumentó de 0,7 a 1,3 cm). La adenopatía en la cadena mamaria interna derecha, a nivel de la aurícula derecha, no ha variado de tamaño, pero si ha aumentado una en la cadena mamaria izquierda a la altura del arco aortico. Adenopatias paracardíacas anteriores y posteriores derechas aumentadas de tamaño, las mayores de aproximadamente 15 mm de diámetro (en control previo eran prácticamente imperceptibles). Pequeños nodulos pulmonares bilaterales sin cambios con respecto a tomografia previa. Grandes vasos mediastínicos de calibre normal. Corazón de tamaño normal. No observo derrame pericárdico.
IMPRESIÓN: Adenopatías axilares bilaterales, intercostales inferiores a izquierda, de las cadenas mamarias y paracardíacas, con aumento de tamaño de muchas de ellas. Pequeños nodulos pulmonares de naturaleza indeterminada, sin cambios.